Informe de TC de tórax
Descripción de hallazgos: Se logra adecuado contraste a nivel de arteria pulmonar y ramas segmentarias. Defectos de llenado correspondientes a trombos en arteria pulmonar derecha y sus ramas: interlobar y segmentarias de los lóbulos medio e inferior derechos y para los segmentos apical y posterior del lóbulo superior . Trombos en arterias pulmonar izquierda, para el segmento apicoposterior del lóbulo superior izquierdo y para el segmentos basal posterior del lóbulo inferior izquierdo. Arteria pulmonar a nivel de la bifurcación muestra aumento de calibre hasta 31mm. Cámaras cardiacas de tamaño normal, con leve desviación de septo hacia izquierda y con relación VD/VI mayor a 1. Árbol tráqueo-bronquial principal permeable. Grandes vasos mediastínicos de trayecto y calibre normales. Pulmones bien insuflados, con regiones hipodensas, heterogéneas, en cuña que pudieran corresponder a focos de infarto en segmento posterior del LSD, en segmentos basales posterior y lateral del lóbulo inferior izquierdo. No se observa derrame pleural. No se observa linfonodos mediastínicos aumentados de tamaño.
Impresión: Tromboembolismo pulmonar masivo, con focos de infarto pulmonar bilateral y signos de hipertensión pulmonar.